Tomografía computada de tórax

Hallazgos:
Vía aérea principal permeable. No se observa focos de condensación. Bandas atelectásicas bibasales. Algunas opacidades mal definidas centrolobulillares en vidrio esmerilado en los segmentos basales del lóbulo inferior derecho. Enfisema paraseptal sustancial bilateral. No se observa derrame pleural. Persiste tejido con densidad partes blandas extrapleural basal y posterior a derecha, de 13 mm de espesor (versus 16 mm de espesor máximo en examen previo), actualmente es menos nodular. el nódulo retrocrural derecho no ha variado de tamaño, mide 15 por 30 mm. Muy pequeños nódulos retrocrurales izquierdos, sin cambios. Grandes vasos mediastínicos de calibre conservado. Catéter yugular derecho con extremo distal en vena cava superior. Enfisema de partes blandas cervical inferior derecho, en sitio de entrada del catéter. Corazón de tamaño normal, no se observa derrame pericárdico. Persiste morfología nodular de la pared lateral del VI. No se observaron adenopatías mediastínicas ni axilares, tampoco hiliares. Ginecomastia bilateral. Persisten algunos nódulos perirrenales bilaterales, dilatación de la pelvis renal izquierda, con extremo de drenaje en la unión pieloureteral. Nódulo peritoneal anterior epigástrico de 15 mm sólido.

Impresión diagnóstica:
Pequeñas opacidades en vidrio esmerilado en el lóbulo inferior derecho, de aspecto inflamatorio. Leve disminución del tejido con densidad de partes blandas extrapleural derecho. Resto del examen sin cambios significativos.